Informe de TC de tórax
Hallazgos: Árbol tráqueo-bronquial principal permeable. Arquitectura pulmonar conservada. No se observa imágenes de condensación ni nódulos pulmonares sospechosos. Pequeñas calcificaciones pleurales en seno costofrénico posterior izquierdo. Pericardio sin alteraciones. Origen común del tronco braquiocefálico y arteria carótida común izquierda (arco bovino). El tronco de la arteria pulmonar mide 29 mm y la raíz aortica 40 mm, ambas en límite normal-alto, sin cambios. Calcificaciones parietales aórticas. Corazón de tamaño normal. Calcificaciones coronarias. No se observa linfonodos mediastínicos aumentados de tamaño. No se observa derrame pleural o pericárdico. Esqueleto torácico sin lesiones destructivas. Calcificaciones tiroideas. Linfonodos de hasta 6 mm en el ligamento gastrohepático, de origen indeterminado.
Impresión: Aterosclerosis aórtica y coronaria.